Tomografía computada de tórax
Descripción de hallazgos: Vía aérea central principal permeable. No se identifican focos de condensación. Opacidad nodular sólida de 6mm en el segmento anterior de lóbulo inferior derecho (imagen 216). Corazón de tamaño normal. Grandes vasos del mediastino permeables y de calibre conservado. Superficies pleurales y pericardio sin alteraciones. Linfonodos mediastínicos de tamaño normal. Esqueleto torácico sin lesiones agresivas evidentes.
Impresión: Estudio torácico sin evidencias de neumonía. Opacidad nodular derecha, indeterminada.